Tomografía computada de tórax
Hallazgos: Examen técnicamente adecuado, con buena opacificación de la arteria pulmonar y sus ramas. No se observan defectos de llene de árbol arterial pulmonar compatible con trombos. El tronco de la arteria pulmonar mide 24 mm. Ausencia de opacificación del tronco venoso braquiocefálico izquierdo, asociada a aumento de atenuación del tejido adiposo adyacente, pérdida de definición de la pared de la vena y la presencia de una lesión hipodensa en el espesor, ovalada, de paredes cantantes que mide 14 mm. La vena yugular izquierda no presenta evidentes signos de trombosis. Cámaras cardíacas de tamaño normal, con una relación ventrículo derecho / ventrículo izquierdo menor a 1. Grandes vasos mediastínicos sin alteraciones. No se observa linfonodos mediastínicos aumentados de tamaño. Linfonodos supraclaviculares (grupo 1) levemente aumentados de tamaño. Superficies pleurales lisas. Pericardio sin alteraciones. Arbol tráqueo bronquial principal permeable. Pulmones adecuadamente insuflados, sin imágenes de condensación ni nódulos. Atelectasias subsegmentarias en lóbulo medio y ambos lóbulos inferiores.
Impresión: Examen sin evidencias de tromboembolismo pulmonar actual. Trombosis del tronco braquiocefálico izquierdo, asociado a cambios inflamatorios locales a nivel retroesternal.